TC de tórax

Hallazgos:
Aorta torácica de calibre y trayecto conservados en todos sus segmentos. Presenta algunas placas de ateroma calcificadas de predominio en el arco aórtico, no significativas. Dilatación del tronco de la arteria pulmonar. Mide 39 mm de diámetro. Corazón aumentado de tamaño a expensas de cavidades cardíacas izquierdas. Válvula aórtica calcificada. Ateromatosis coronaria. Adenopatías paratraqueales derechas de hasta 12 mm. Leve derrame pericárdico. Moderado derrame pleural derecho y leve derrame a izquierda, con un componente cisural. Árbol traqueo-bronquial principal permeable. Área de vidrio esmerilado basal derecha. Engrosamiento septal de predominio en ambos LS sugerente de congestión pulmonar. Nódulo pulmonar sólido de 8 mm de diámetro en el segmento apical del LSD (I:65) y nódulo en vidrio esmerilado en el segmento ápico-posterior del LSI de 6 mm de diámtro (I:85). Enfisema centrolobulillar y paraseptal de predominio hacia apical. Atelectasias subsegmentarias en segmentos basales de ambos lóbulos inferiores, LM y língula. Esqueleto torácico sin lesiones óseas traumáticas ni destructivas.

Impresión diagnóstica:
Foco de vidrio esmerilado basal derecho. Considerar origen inflamatorio infeccioso. Derrame pleural bilateral, más acentuado a derecha. Adenopatías paratraqueales derechas. Signos de congestión pulmonar. Cardiomegalia y dilatación del tronco de la arteria pulmonar, sugerente de hipertensión pulmonar. Nódulos pulmonares bilaterales de naturaleza indeterminada. Moderado enfisema. Ateromatosis cálcica aorto-coronaria.